TC DE TÓRAX

HALLAZGOS:
Árbol tráqueo-bronquial principal de calibre conservado. El foco de condensación del segmento posterior del LID ha aumentado de extensión, sin áreas de cavitacion. El foco de condensación del LII ha disminuido de tamaño. Engrosamiento parietal bronquial más acentuado en lóbulos inferiores sin cambios. Enfisema paraseptal y centrolobulillar leve que predomina en lóbulos superiores sin cambios. Pulmones bien insuflados, sin imágenes de condensación ni nódulos. No se observa neumotórax. Derrame laminar derecho Persisten adenopatias mediastinicas y axilares, sin cambios. Grandes vasos mediastínicos de trayecto y calibre normal. Calcificaciones parietales aórticas. Corazón de tamaño normal, sin derrame pericárdico. Las imágenes paravertebrales descritas no presentan cambios.

IMPRESIÓN:
Aumento de la extensión del foco de consolidación del lóbulo inferior derecho. Reducción del tamaño del foco de condensación del lóbulo inferior izquierdo. Resto del examen sin cambios.